Informe de TC de tórax

Hallazgos:
Bronquiectasias bilaterales, cilíndricas y varicosas, que comprometen el lóbulo superior derecho, lóbulo medio y lóbulo superior izquierdo asociado a imágenes nodulares correspondientes a impactación mucosa de la vía aérea e importante dilatación de arterias bronquiales, especialmente derechas. Granulomas calcificados en el lóbulo superior derecho de 4 y 5 mm de diámetro. No se observan nódulos ni focos de condensación. Superficies pleurales normales. Grandes vasos de configuración y calibre conservado. Aurícula derecha prominente. Engrosamiento significativo de la región distal del esófago. Formación aérea en el mediastino superior adyacente a la pared traqueal de 2.7 cm de diámetro, con aspecto de un traqueocele.

Impresión diagnóstica:
Examen sin hallazgos sugerentes de diseminación secundaria intratorácica. Bronquiectasias bilaterales asociado a impactación mucosa de la vía aérea e importante dilatación de arterias bronquiales. Traqueocele. Moderado engrosamiento de la pared esofágica inferior.